Hallazgos: Aorta torácica de calibre conservado en todos sus segmentos, sin imágenes sugerentes de disección o hematoma intramural. Placas marginales calcificadas en la aorta abdominal. Los segmentos visibles de los vasos supraaórticos y arterias subclavias presentan calibre conservado, sin áreas de estenosis ni imágenes sugerentes de disección. El tronco de la arteria pulmonar mide 25 mm de diámetro. Corazón aumentado de tamaño con crecimiento auricular izquierdo y relación VD/VI < 1. Ateromatosis calcificada de arterias coronarias. Pericardio sin alteraciones. No se observan linfonodos mediastínicos aumentados de tamaño. No se identifica derrame pleural. Vía aérea principal permeable. Opacidades en vidrio esmerilado subpleurales bibasales, de predominio los segmentos pulmonares posteriores, que impresionan de aspecto hipoventilatorio. No se visualizan nódulos pulmonares mayores de 5 mm. No se aprecian lesiones óseas de aspecto agresivo. Hernia hiatal por deslizamiento de 33 mm.
Impresión diagnóstica: Ateromatosis calcificada aórtica y de arterias coronarias. Cardiomegalia. Hernia hiatal.